Informe de TC de tórax
Hallazgos: Examen técnicamente adecuado, con buena opacificación de la arteria pulmonar y sus ramas.No se observan defectos de llene en el árbol arterial pulmonar compatibles con trombos. Tronco de la arteria pulmonar de 23 mm de diámetro. Corazón aumentado de tamaño, con relación VD/VI < 1. Resto de grandes vasos mediastínicos de calibre y trayecto conservados. Ateromatosis cálcica de aorta y troncos supra-aorticos. No se observan linfonodos mediastínicos aumentados de tamaño. No se observa derrame pleural. Pericardio sin alteraciones. Árbol traqueo-bronquial principal permeable. No se observan focos de condensación. Nódulo pulmonar sólido de forma alargada en el segmento apical del LSD, mide 6 mm ( imagen 108) Imágenes quisticas aisladas bilaterales de hasta de 7 mm. Esqueleto torácico sin lesiones traumáticas ni infiltrativas evidentes.
Impresión: Examen sin evidencias actuales de tromboembolismo pulmonar. Nódulo pulmonar derecho. Cardiomegalia. Ateromatosis cálcica de aorta y troncos supra-aorticos.